Informe de TC de tórax

Hallazgos:
Arbol tráqueo-bronquial principal permeable. Opacidad de bordes irregulares y con calcificaciones internas en el lóbulo superior derecho, la cual mide 29 x 24 mm en sus diámetros mayores, sin cambios respecto a estudios previos. Enfisema paraseptal bilateral, de carácter leve y predominio en lóbulos superiores, sin variación. No se observa focos de condensación. No se identifica derrame pleural. Corazón de tamaño normal. Pericardio sin alteraciones. Grandes vasos mediastínicos de trayecto y calibre normal. Nódulo en mediastino anterior, de 10 mm, sin cambios. No se observan adenopatías mediastínicas. Esqueleto óseo sin lesiones traumáticas ni destructivas evidentes. Espondilosis dorsal multisegmentaria.

Impresión diagnóstica:
Opacidad pulmonar retráctil parcialmente calcificada del vértice derecho, estable respecto a estudios previos. Enfisema leve. Nódulo en mediastino anterior, estable.